Descripción de hallazgos: Árbol tráqueo-bronquial principal permeable. Bronquiectasias basales bilaterales, mayores a izquierda, algunas de ellas con impactación mucosa. Pulmones moderadamente insuflados, sin imágenes de condensación. Signos obstructivos de la vía aérea asociado a las bronquiectasias. No se observan nódulos sospechosos. Grandes vasos mediastínicos de trayecto y calibre normal. Tronco de arteria pulmonar mide 26mm. Aorta ascendente mide 32 mm y su porción descendente 22 mm. No se observa derrame pleural. Linfonodo paratraqueal izquierdo levemente aumentado de tamaño. Corazón de tamaño normal. Osteopenia. Fracturas costales con signos de consolidación en evolución.
Impresión: Sin hallazgos sugerentes de neumonia. Bronquiectasias basales bilaterales, en mayor número a izquierda, algunas de ellas con impactación mucosa.